TC DE TÓRAX

HALLAZGOS:
Vía aérea principal permeable. No se observa focos de condensación. Nódulo pulmonar de 3 mm en el segmento lateral del lóbulo medio (imagen 169). Nódulo sólido de 6 mm en el segmento basal posterior del lóbulo inferior derecho (imagen 256). No se observa derrame pleural. Grandes vasos mediastínicos permeables y de calibre conservado. Calcificaciones en la raíz aórtica. Corazón de tamaño normal. No se observa derrame pericárdico. Linfonodo paracardíaco derecho de 8 mm. Restantes linfonodos mediastínicos de tamaño normal. No se visualiza la glándula tiroides. Esqueleto torácico sin lesiones destructivas.

IMPRESIÓN DIAGNÓSTICA:
Nódulos pulmonares derechos de naturaleza indeterminada. Pequeña adenopatía paracardíaca derecha.